TC de tórax

Hallazgos:
Se obtiene contraste adecuado de la arteria pulmonar y sus ramas. No se observa imagen de trombo. Tronco de la artéria pulmonar de calibre normal. Relacion VD/VI menor a 1. Árbol tráqueo-bronquial principal permeable. Tubo endotraqueal en posición adecuada. Linea venosa en vena cava superior. Marcapasos en aurícula derecha y tracto de salida del VD. Foco de condensación en ambos lobulos inferiores, sin cambios significativos. Regresion parcial del foco de condensación del segmento posterior del lobulo superior derecho y de las opacidades de relleno alveolar en lobulo superior izquierdo y lobulo medio. Derrame pleural bilateral, mayor a derecha.

Impresión:
Examen negativo para tromboembolismo pulmonar. Condensacion de ambos lobulos inferiores.